INFORME DE TC DE TÓRAX
DESCRIPCIÓN DE HALLAZGOS: Vía aérea principal permeable. No se observa focos de condensación ni han aparecido nuevos nódulos pulmonares. Dos densidades nodulares en vidrio esmerilado de 3 y 5mm en segmentos posterior del lóbulo superior derecho y superior del lóbulo inferior derecho (imágenes 118 y 159 de la serie 5 respectivamente), que no han variado respecto a estudios previos desde el año 2017. Bandas atelectásicas en língula y lóbulo medio. Superficies pleurales y pericardio sin alteraciones. Corazón de tamaño normal. Aorta torácica de calibre normal, permeable y sin alteraciones parietales significativas. Leve dilatación del tronco de la arteria pulmonar, mide 31 mm. Linfonodos mediastínicos de tamaño normal. Esqueleto torácico sin lesiones de carácter agresivo.
IMPRESIÓN: Estudio sin evidencia de diseminación torácica de primario en seguimiento. Opacidades nodulares en vidrio esmerilado derechas inespecíficas, sin cambios. Leve dilatación de la arteria pulmonar.